Informe de TC de tórax
Descripción de hallazgos: Examen técnicamente adecuado, con buena opacificación de la arteria pulmonar y sus ramas. No se observan defectos de llene en el árbol arterial pulmonar compatibles con trombos. Tronco de la arteria pulmonar de 28 mm de diámetro. Cámaras cardiacas de tamaño conservado, con relación VD/VI menor a 1. Adenopatía paratraqueal superior izquierda, paraaórticas e hiliar izquierda de hasta 11 mm. No se observa derrame pleural ni pericárdico. Árbol traqueo-bronquial principal permeable. Focos de condensación parchados en lóbulo superior izquierdo, de distribución peribroncovascular y periférica, con engrosamiento septal con apariencia de empedrado y otros muy pequeños focos peribroncovasculares en el lóbulo inferior izquierdo. En el esqueleto torácico no se observan lesiones óseas destructivas. Algunos cambios degenerativo en la columna torácica. Pequeña hernia hiatal. Leve aumento de tamaño de la glándula tiroides.
Impresión: Examen sin evidencias de tromboembolismo pulmonar. Neumopatía multifocal izquierda, con mayor compromiso del lóbulo superior, patrón atípico para COVID-19. Adenopatías mediastínicas e hiliares a izquierda. Bocio leve.